Tomografía computada de tórax

Hallazgos:
Tráquea y bronquios principales permeables. Nódulo sólido de 4 mm en el segmento basal anteromedial del lóbulo inferior izquierdo. No se observan condensaciones. Superficies pleurales lisas. Corazón de tamaño normal. Pericardio sin alteraciones. Grandes vasos mediastínicos de calibre conservado, permeables. El tronco de la arteria pulmonar mide 22 mm. No se identifica linfonodos mediastínicos aumentados de tamaño. No se visualizan lesiones óseas destructivas.

Impresión:
Nódulo pulmonar izquierdo, de aspecto inespecífico.